Tomografía computada de tórax
Hallazgos: Examen técnicamente adecuado, con buena opacificación de la arteria pulmonar y sus ramas. No se observan defectos de llene en el árbol arterial pulmonar compatibles con trombos. Tronco de la arteria pulmonar aumentado de tamaño, mide 26 mm de diámetro. La relación AP/Aorta mayor de 1. Prominencia de las cámaras cardiacas derechas, con relación VD/VI mayor de 1. Grandes vasos mediastínicos sin alteraciones. No se observan linfonodos mediastínicos mayores de 10 mm. Superficies pleurales y pericardio sin alteraciones. No se observa derrame pleural. En ventana pulmonar, mantiene la presencia de vidrio esmerilado parcheado peribroncovascular, de predominio en el lóbulo medio, língula y lóbulo inferior izquierdo, sin cambios respecto a examen previo. Bronquioloectasias por tracción. Enfisema paraseptal leve. Árbol traqueo-bronquial principal permeable. Esqueleto torácico sin lesiones.
Impresión diagnóstica: Examen sin evidencias de tromboembolismo pulmonar. Enfermedad pulmonar intersticial fibrosante no UIP, sin cambios. Signos sugerentes de hipertensión pulmonar.